TOMOGRAFÍA COMPUTADA DE TÓRAX

DESCRIPCIÓN DE HALLAZGOS:
Árbol traqueo-bronquial principal permeable. Pulmones adecuadamente insuflados, sin imágenes de condensación. Algunos nódulos centrolobulillares en la periferia LID y segmento superior de la língula, algunos con morfología en árbol en brote. Nódulo subsólido de 4 mm en el segmento anterior del LSD (imagen 54). Nódulos sólidos de hasta 4 mm en el segmento lateral del LII (imagen 85) y en segmento lateral del LID (imagen 66 y 69) Superficies pleurales y pericardio sin alteraciones. Corazón de tamaño normal. Grandes vasos mediastínicos de trayecto y calibre normales. No se observan linfonodos mediastínicos aumentados de tamaño. Esqueleto torácico sin lesiones.

IMPRESIÓN:
Pequeños nódulos pulmonares bilaterales de naturaleza indeterminada.